Informe de TC de tórax

Hallazgos:
Aorta torácica de calibre y trayecto conservados en todos sus segmentos, presenta un calibre máximo de 38 mm a nivel de la aorta ascendente tubular. No se identifican estenosis significativa, flaps de disección ni imágenes sugerentes de hematomas intramurales en el segmento torácico. Presenta moderada cantidad de placas ateromatosas hipodensas parcialmente calcificadas en aorta y troncos supraaórticos. Troncos supraaórticos de configuración habitual, con placas ateromatosas algo mayores en origen de la arteria subclavia izquierda. Tronco de la arteria pulmonar de 30 mm de diámetro, con relación arteria pulmonar / aorta menor de 1. Diminución de calibre del tronco venoso braquiocefálico hasta la confluencia con la subclavia derecha y abundante circulación colateral, hallazgos sugerentes de trombosis crónica parcial. Corazón de tamaño normal. Calcificaciones en el plano valvular aórtico. Extensas calcificaciones en vasos coronarios. No identifico linfonodos mediastínicos ni hiliares mayores de 10 mm. Superficies pleurales y pericardio sin alteraciones. Vía aérea central permeable. Escasas secreciones en bronquio fuente izquierdo. Persisten sin variación significativa las opacidades reticulares bilaterales de distribución predominante basal subpleural asociadas a tenue vidrio esmerilado. No se observa panalización. El nódulo pulmonar de contornos lobulados del lóbulo inferior izquierdo de 23 mm (imagen 232) no muestra cambios significativos de tamaño. Acuñamiento anterior de vértebras dorsales medias, con aspecto de fracturas antiguas, sin cambios.

Impresión diagnóstica:
Moderada ateromatosis aórtica y de troncos supraaórticos en su segmento torácico. Enfermedad ateromatosa de vasos coronarios. Signos de trombosis crónica parcial del tronco venoso braquiocefálico. Enfermedad pulmonar intersticial difusa, con patrón de posible UIP, estable. Nódulo pulmonar del lóbulo inferior izquierdo, estable.